TC de tórax
Hallazgos: Examen por artefacto de movimiento. Examen técnicamente adecuado, con buena opacificación de la arteria pulmonar y sus ramas. No se observan defectos de llene en el árbol arterial pulmonar compatibles con trombos. Tronco de la arteria pulmonar de 21 mm de diámetro. Cámaras cardiacas de tamaño conservado, con relación VD/VI < 1. Grandes vasos mediastínicos sin alteraciones. No se observan linfonodos mediastínicos aumentados de tamaño. Superficies pleurales y pericardio sin alteraciones. Árbol traqueo-bronquial principal permeable, con tubo orotraqueal a 5 mm de la carina. Pulmones adecuadamente insuflados, lesión cavitada en la cara posteromedial del lóbulo medio, la cual mide 16 mm. Nódulo en la língula, de 13 mm (imagen 152), inespecífico. No se observan imágenes de condensación. pequeños bandas. Pequeñas bandas atelectásicas subsegmentarias postero basales bilaterales. Esqueleto torácico sin lesiones.
Impresión diagnóstica: Examen sin evidencias de tromboembolismo pulmonar. Lesión cavitada del lóbulo medio y nódulo lingular, inespecíficos.